HALLAZGOS:
Tráquea y bronquios permeables. Bronquiectasias cilíndricas y quísticas en el lóbulo medio y lóbulo inferior derecho. Patrón nodular perilinfático pulmonar bilateral, confluente en ambos lóbulos superiores, mayores a derecha, determinando retracción pleural, bronquial y calcificaciones. Persisten del mismo tamaño respecto del control previo. Se ha agregado nódulo subpleural excavado en segmento superior del lóbulo inferior izquierdo de 33 mm, de paredes engrosadas, comunicado con bronquio subsegmentario. Nódulo sólido irregular en el segmento basal posterior del lóbulo inferior derecho, sin cambios. Leve engrosamiento intersticial reticular asociado a vidrio esmerilado, bronquiolectasias por tracción periférico de predominio en los lóbulos inferiores. No se observa panal. Atelectasia parcial del lóbulo medio. Mínimo enfisema paraseptal leve en los lóbulos superiores. No hay evidencia derrame pleural. Corazón de tamaño normal. Arteria pulmonar de calibre normal. Aorta de calibre y trayecto normales. Dilatación de arterias bronquiales hasta 3 mm de la aorta descendente. También se observa algunas colaterales de arterias frénicas y mamaria interna derechas hacia lóbulo medio y lóbulo inferior derecho. Múltiples linfonodos calcificados cervicales inferiores, hiliares y en mediastino sin cambios. No se han agregado lesiones óseas.

IMPRESIÓN:
Nódulo excavado en el lóbulo inferior izquierdo no visible en el estudio previo. Por su rápida evolución, considerar origen inflamatorio-infeccioso (TBC), parece menos probable lesión neoplásica. Hallazgos compatibles con neumoconiosis (silicosis), con elementos de fibrosis masiva progresiva, sin variaciones significativas. Bronquiectasias derechas. Dilatación de arterias bronquiales.